Informe de TC de tórax

Hallazgos:
Examen técnicamente adecuado, con buena opacificación de la arteria pulmonar y sus ramas. No se observan defectos de llene en el árbol arterial pulmonar hasta ramas segmentarias. Tronco de la arteria pulmonar de 27 mm de diámetro. Cámaras cardiacas de tamaño conservado, con relación VD/VI < 1. Grandes vasos mediastínicos sin alteraciones. No se observan linfonodos mediastínicos aumentados de tamaño. Árbol traqueo-bronquial principal permeable a 32 mm de la carina. Banda atelectásica basal derecha. Condensación atelectásica basal izquierda. No se observa derrame pleural ni neumotórax. Catéter venoso central con extremo en aurícula derecha. Sonda enteral avanzada a abdomen.

Impresión:
Examen sin evidencias de tromboembolismo pulmonar hasta ramas segmentarias. Condensación atelectásica basal izquierda Banda atelectásica basal derecha